Informe de TC de tórax
Hallazgos: Árbol traqueo-bronquial principal permeable. No se observa focos de condensación ni nódulos sospechosos. Superficie pleural y pericárdica sin alteraciones. Corazón de tamaño normal. Grandes vasos mediastínicos de calibre y trayecto normales. El tronco de la arteria pulmonar mide 23 mm. No se observan linfonodos mediastínicos mayores de 10 mm. Linfonodos axilares bilateral prominentes, sin cambios respecto a estudio previo. No se observan lesiones óseas traumáticas ni destructivas. Catéter de reservorio ubicado en pectoral derecho con extremo distal en vena cava superior.
Impresión diagnóstica: Control Ca. Gástrico operado sin signos de diseminación torácica.